Tomografía computada de tórax
Hallazgos: Árbol traqueo-bronquial principal permeable, con engrosamiento bronquial, sin cambios. Persisten los numerosos nódulos centrolobulillares con morfología de árbol en brote de predominio en LID y LM, de menor cuantía y menos confluentes que en examen previo. Se asocian a algunas atelectasias subsegmentarias basales derechas. No se observan imágenes de condensación ni nódulos sospechosos. Superficies pleurales y pericardio sin alteraciones. Corazón y grandes vasos mediastínicos de trayecto y calibre normales. No se observan linfonodos mediastínicos aumentados de tamaño. Resto sin cambios.
Impresión: Control de bronquiolitis infecciosa, con signos de remisión parcial.